HALLAZGOS:
Artefacto por movimiento y estudio en espiración, lo que limita la evaluación del examen. Árbol traqueo-bronquial principal permeable, con algunos tapones mucosos en los bronquios para el lóbulo medio. Vidrio esmerilado difuso, que impresiona estar en contexto de hipoventilación. Focos de condensación en los segmentos apical y ápico posterior de ambos lóbulos superiores y en el lóbulo medio. Enfisema paraseptal substancial bilateral, con distorsión de la arquitectura en ambos lóbulos inferiores y enfisema pulmonar centrilobular moderado. Derrame pleural moderado a severo derecho, con ubicación en región anti declive en la base pulmonar, lo que sugiere loculación. Atelectasia pasiva casi completa del lóbulo inferior derecho. Corazón de tamaño normal. Mínimo derrame pericárdico, con bolsillo anterior de hasta 6 mm. Esclerosis cálcica de la válvula aórtica. Grandes vasos mediastínicos de trayecto y calibre normales. Ateromatosis calcificada del arco aórtico y vasos supraaórticos. No se observan linfonodos mediastínicos que midan más de 10 mm. Linfonodo epicardio -frénico de 8 mm. Esqueleto torácico sin lesiones. En este estudio no contrastado se observan lesiones focales hepáticas hipodensas mal definidas en el lóbulo hepático derecho. Bazo de 135 mm.

IMPRESIÓN DIAGNÓSTICA:
Focos de condensación, con mayor compromiso del lóbulo medio, indeterminado para neumonía COVID 19. Derrame pleural derecho moderado a severo, con signos que sugieren loculación. Atelectasia pasiva secundaria casi completa del LID. Mínimo derrame pericárdico. Enfisema pulmonar. Ateromatosis aórtica y de vasos supraaórticos. Lesiones focales hepáticas hipodensas, de naturaleza indeterminada. Leve esplenomegalia.